TC DE TÓRAX

DESCRIPCIÓN DE HALLAZGOS:
Se han resuelto los focos de relleno alveolar en el segmento posterior del lóbulo superior derecho. Persisten escasas densidades centrolobulillares en el segmento superior del LID sugerentes de bronquiolitis. Ha aumentado de tamaño una adenopatía paraesofágica izquierda de 16 mm, a la altura del arco aórtico, con aumento de densidad del tejido adiposo circundante y pérdida del plano de clivaje con la pared del esófago. Se ha hecho evidente además hipodensidad central sugerente de necrosis. Las restantes adenopatías hiliares y mediastínicas no presentan cambios significativos Enfisema pulmonar y pequeños nódulos pulmonares sólidos bilaterales sin cambios. Grandes vasos mediastínicos y corazón, sin alteraciones.

IMPRESIÓN:
Resolución de los focos de condensación del lóbulo superior derecho. Adenopatía paraesofágica con centro necrótico ¿TBC?.